Tomografía computada de tórax
Descripción de hallazgos: Árbol traqueo-bronquial principal permeable. Enfisema pulmonar centroacinar no confluente. Se identifican algunos pequeños focos de condensación y en vidrio esmerilado mal delimitados bilaterales, de ubicación predominante periférica. A modo ejemplo destacan algunos focos subpleurales en segmento anterior del LSD, segmentos superior y basal posterior del lóbulo inferior derecho (imágenes 159 y 191), anterior del lóbulo superior izquierdo (I: 117). También se aprecian pequeñas opacidades nodulares de hasta la 6 mm en segmento superior del lóbulo inferior izquierdo (I: 154). En particular una opacidad nodular muestra bordes espiculados y mal definidos, mide 9 mm y se ubica en el segmento superior del lóbulo inferior izquierdo (I: 112). No se identifica derrame pleural ni neumotórax. Corazón de tamaño normal. No se identifica derrame pericárdico. Grandes vasos mediastínicos de trayecto y calibre normales. Ateromatosis parcialmente calcificada de la aorta y tronco arterial braquiocefálico. No se observan linfonodos mediastínicos aumentados de tamaño. Alteración difusa de la densidad ósea de cuerpos vertebrales, del manubrio y cuerpo del esternón y de las cabezas humerales, con algunas lesiones escleróticas indeterminadas. Fractura del cuerpo vertebral de T12, con hundimiento de ambas plataformas y de bordes escleróticos. También se observan fracturas de las plataformas de los cuerpos vertebrales de L1 y L3. Aumento de tamaño del lóbulo tiroideo derecho, con presencia de nódulos mal delimitados de hasta 15 mm.
Impresión diagnóstica: Focos de condensación multifocales predominantemente periféricos, si bien pudieran tener un origen inflamatorio infeccioso, dado su distribución característica considerar dentro de la posibilidades focos de neumonía organizada. Nódulos pulmonares izquierdos indeterminados, con uno de ellos de morfología espiculada. Considerar controlar su evolución en 6-8 semanas dado su aspecto sospechoso. Enfisema pulmonar leve. Alteración difusa de la densidad de los cuerpos vertebrales y lesiones escleróticas, con fractura de cuerpos vertebrales dorsales y lumbares. Eventualmente estudiar en forma dirigida para descartar un origen neoplásico. Ateromatosis aórtica y vasos supraaórticos. Nódulos tiroideos derechos, que pueden ser adecuadamente caracterizados con ecografía.